Tomografía computada de tórax
Hallazgos: Árbol traqueo bronquial principal permeable, de trayecto tortuoso, con calcificaciones parietales bronquiales y bronquiectasias por tracción, con predominio en los lóbulos inferiores. Se mantiene de similar extensión la panalización subpleural bilateral, mayor en el lóbulo inferior derecho, asociada a patrón reticular y tenues áreas en vidrio esmerilado de predominio en los lóbulos inferiores. Superficies pleurales y pericardio sin alteraciones. Corazón de tamaño aumentado. Calcificaciones coronarias. Dilatación del tronco de la arteria pulmonar, mide 33 mm. No se identifican defectos de llene de sus ramas, sugerentes de trombos. Aorta torácica de calibre conservado, con trayecto tortuoso. Ateromatosis cálcica del arco aórtico, vasos supraaórticos y aorta descendente. Tronco común para la carótida izquierda y el tronco braquiocefálico, como variante anatómica. Linfonodo hiliar izquierdo prominente, sin cambios. Esqueleto torácico sin lesiones óseas de aspecto agresivo. Cambios degenerativos dorsolumbares asociadas a fractura por aplastamiento de T9, que determina hipercifosis de la columna a dorsal.
Impresión: Enfermedad pulmonar intesticial difusa fibrótica, con patrón de neumonía intersticial usual, asociada a opacidades en vidrio esmerilado que pudiese estar en contexto de exacerbación aguda. Dilatación de la arteria pulmonar. Cardiomegalia. Ateromatosis aortocoronaria.